TC de tórax
Descripción de hallazgos: Examen técnicamente adecuado, con buena opacidad de la arteria pulmonar y sus ramas. No se observan defectos de llene en el árbol arterial pulmonar, compatibles con trombos. Tronco de la arteria pulmonar mide 27 mm. Ateromatosis calcificada marginal de la pared aórtica y de arterias coronarias. Cámaras cardiacas de tamaño conservado, con relación VD/VI menor a 1. Se observan algunos linfonodos en el mediastino posterior, el mayor de ellos mide 8 mm de eje menor. Y linfonodos calcificados subaórticos, para aórticos y para traqueales izquierdos. Placas pleurales apicales bilaterales calcificadas, mayores a derecha, asociadas a retracción del parénquima subyacente y bandas parenquimatosas, bronquiectasias apicales derechas, además de placas calcificadas de pleura parietal basales derechas. Patrón reticular interlobulillar e intralobulillar, subpleural principalmente en la región apical derecha y ambas bases pulmonares. Enfisema centro lobulillar y paraseptal bilateral, mayor en ambas regiones apicales. No se observan imágenes de condensación ni nódulos sospechosos. Esqueleto torácico sin lesiones traumáticas ni infiltrativas evidentes.
Impresión diagnóstica: Examen sin evidencias de tromboembolismo pulmonar. Enfisema pulmonar. Cambios cicatriciales en ambos lóbulos superiores mayor derecha, posiblemente secundario a una TBC previa. Leves cambios fibrosos basales. Ateromatosis aórtica y de arterias coronarias.